Informe de TC de tórax

Hallazgos:
Árbol tráqueo bronquial principal permeable. Ya no es visible el tubo endotraqueal. Sonda enteral con su extremo hacia el abdomen Persisten los focos de condensación pulmonar descritos en examen previo. Ha aumentado el derrame pleural a derecha y presenta loculaciones en forma bilateral. Ha disminuido levemente de cuantía el derrame pericárdico, el que presenta zonas hiperdensas sugerentes de contenido hemático. Ha aumentado el calibre del tronco de la arteria pulmonar a 3,8 cm Corazón aumentado de tamaño. Calcificaciones coronarias. Ateromatosis cálcica aórtica. Prótesis mitral y tricuspidea y alambres de sutura esternal. Prácticamente ha desaparecido el enfisema subcutáneo. Linfonodos mediastínicos aumentados de tamaño.

Impresión:
Derrame pleural bilateral loculado ¿ empiema ?. Leve disminución del hemopericardio. Persisten los focos de condensación pulmonar. Signo sugerente de hipertensión pulmonar.